TC de tórax

Hallazgos:
Cáncer de colon operado. Última tomografía para comparar de agosto de 2018. Hallazgos. Vía aérea principal permeable. No se observa focos de condensación. Pequeños nódulos centrolobulillares con morfología de "árbol en brote" en el segmento posterior del lóbulo superior derecho. Opacidad en vidrio esmerilado subpleural en el segmento lateral del lóbulo medio de aproximadamente 14 mm. Bandas atelectásicas en la língula. No se observa derrame pleural. Grandes vasos mediastínicos permeables y calibre conservado. Corazón de tamaño normal, no se observa derrame pericárdico. Tampoco se identifican adenopatías. Sin lesiones óseas de carácter agresivo.

Impresión diagnóstica:
Sin evidencia de diseminación torácica. Signos de bronquiolitis infecciosa en el lóbulo superior derecho y pequeño foco de vidrio esmerilado en el lóbulo medio, que también paso de origen inflamatorio.